Informe de TC de tórax
Descripción de hallazgos: Adecuado contraste de la arteria pulmonar y sus ramas, no se observa defectos de llenado sugerentes de trombos. Tronco arterial pulmonar de calibre normal. Corazón de tamaño normal, no se observa derrame pericárdico. Aorta torácica permeable de calibre normal. No se observa adenopatías ni derrame pleural. Vía aérea principal permeable. No se observa focos de condensación ni nódulos sospechosos. Sin lesiones óseas de carácter agresivo.
Impresión: Sin evidencia de tromboembolismo pulmonar.